Hallazgos. Tráquea y bronquios de calibre normal, permeables. Pequeños nódulos pulmonares calcificados, benignos. Fino retículo subpleural en língula, lóbulo medio y segmentos anteriores de los lóbulos inferiores. No se identifica nódulos pulmonares sospechosos ni áreas de condensación. No hay evidencias de derrame pleural. Corazón de tamaño normal. Calcificaciones en arterias coronarias. Arteria pulmonar de calibre normal. Aorta con placas de ateroma calcificadas parietales, así como en el origen de los troncos supraaórticos. Pequeña hernia hiatal por deslizamiento. No se observa adenopatías. Linfonodos mediastínicos e hiliares calcificados. No se identifica lesiones óseas destructivas. Secuelas de fracturas costales anteriores izquierdas. Nódulos tiroideos izquierdos. Disminución difusa de la densidad hepática.

Impresión:
Mínimo retículo subpleural bibasal, inespecífico. Pequeña hernia hiatal. Nódulos tiroideos izquierdos. Ateromatosis aortocoronaria. Esteatosis hepática difusa.